Descripción de hallazgos: Vía aérea principal permeable. Leves dilataciones bronquiolares en los lóbulos superiores. Ha disminuido significativamente de tamaño que el foco condensación periférico del lóbulo superior izquierdo, sólo persiste una pequeña opacidad relleno alveolar residual. Pequeños nódulos en los lóbulos superiores de hasta 4 mm. No se observa nódulos de carácter sospechoso. No han aparecido focos de condensación. No se observa derrame pleural. Grandes vasos mediastínicos permeables y de calibre normal. Corazón de tamaño normal, no se observa derrame pericárdico. No se identifica adenopatías y lesiones óseas destructivas.
Impresión diagnóstica: Resolución casi completa de foco de condensación del lóbulo superior izquierdo.